Tomografía computada de tórax

Hallazgos:
Árbol traqueo-bronquial principal permeable. Tubo orotraqueal a 2 cm de la carina. Falta de permeabilidad de bronquios segmentarios del lóbulo inferior derecho. Condensación y atelectasia del lóbulo inferior derecho y del segmento lateral del lóbulo medio, con respeto de parte del segmento superior del LID. Condensación del lóbulo inferior izquierdo con respeto de segmentos de la língula. Superficies pleurales y pericardio sin alteraciones. Corazón aumentado de tamaño. Grandes vasos mediastínicos de trayecto y calibre normales. Se observa linfonodo de mayor tamaño adyacente a cadena mamaria derecha y algunos linfonodos mediatinicos menores de 10 mm. Esqueleto torácico sin lesiones.

Impresión:
Condensaciones bibasales y de lóbulo medio, con falta de permeabilidad bronquial segmentaria a derecha, sugerente de neumonia multifocal. Cardiomegalia. Adenopatías mediastínicas de aspecto reactivo.